HALLAZGOS: Árbol tráqueo-bronquial principal permeable. Pulmones bien insuflados, sin imágenes de condensación ni nódulos. Pleura de superficie lisa, no se observa derrame pleural. Grandes vasos mediastínicos de trayecto y calibre normal. Corazón de tamaño normal. No se observa linfonodos mediastínicos aumentados de tamaño. Hernia hiatal por deslizamiento asociado a pequeña cantidad de líquido periesofágico inferior derecho.
IMPRESIÓN: Examen sin evidencias de diseminación torácica de su enfermedad de base Hernia hiatal por deslizamiento.